Tomografía computada de tórax
Hallazgos: Tráquea y bronquio principal izquierdo permeable. Bronquio principal derecho de calibre disminuído. Oclusión de bronquios segmentarios apical y anterior del lóbulo superior derecho y disminución de calibre de bronquio para segmento posterior ipsilateral por compresión extrínseca, asociado a atelectasia. Masa sólida en lóbulo superior derecho en control con dimensión en el eje axial de 57 mm (igual al estudio previo que corresponde a la medición transversal), nódulo de 3 mm en el lóbulo superior izquierdo que no estaba presente en estudio anterior (imagen 128) con calcificaciones punteadas, extendiéndose hasta contactar la pleura mediastínica por su aspecto anteromedial de similar tamaño y características a estudio previo. Nódulos calcificados bilaterales menores de 3 mm, sin variaciones significativas. Nódulo de 3 mm en el lóbulo superior izquierdo que no estaba presente en estudio previo (imagen 129). Un pequeño nódulo derecho se observa de discreto mayor tamaño, mide 3 mm. Enfisema paraseptal y centrolobulillar, sin cambios. Pericardio sin alteraciones. No se identifica derrame pleural. Corazón de tamaño normal. Calcificaciones en arterias coronarias. Grandes vasos mediastínicos de calibre y trayecto normales. Ateromatosis de aorta y de vasos supraaórticos. Adenopatías paratraqueales confluentes derechas mide actualmente 18 mm, previamente 20 mm. Adenopatía subcarinal mide actualmente 12 mm, previamente 14 mm; Adenopatía hiliar derecha de hasta 12 mm, sin variación significativa. Adenopatías cervicales inferiores derechas de hasta 11 mm, previamente 13 mm en el mismo corte y en eje corto. Catéter venoso en vena cava superior. Oclusión del tronco venoso braquiocefálico derecho con circulación colateral, posiblemente secuelas de trombosis Esqueleto torácico sin lesiones infiltrativas. Secuelas de fracturas costales bilaterales. Reservorio de quimioterapia en el hemitórax derecho con catéter con extremo distal en aurícula derecha.
Impresión: Neoplasia del lóbulo superior derecho en control, de similar tamaño que en estudio previo Leve disminución de tamaño de las adenopatías paratraqueales, subcarinales y cervicales a derecha. Aparición de un pequeño nódulo en el lóbulo superior izquierdo. Enfisema pulmonar sin cambios. Oclusión del tronco venoso braquiocefálico derecho. Ateromatosis aórtica, coronaria y de vasos supraaórticos.